TC DE TÓRAX

DESCRIPCIÓN DE HALLAZGOS:
Árbol traqueo-bronquial principal permeable. Pulmones adecuadamente insuflados, sin imágenes de condensación ni nódulos. Tres pequeñas calcificaciones de hasta 3 mm a izquierda, sin significado patológico. Retículo periférico bibasal que revierte en adquisición en prono. Leve enfisema centroacinar, de similar magnitud respecto al previo. Fina banda atelectásica basal derecha, estable. Superficies pleurales y pericardio sin alteraciones. Corazón de tamaño normal. Grandes vasos mediastínicos de trayecto y calibre normales. Placas de ateroma calcificadas en el arco aórtico. No se observan linfonodos mediastínicos aumentados de tamaño. Ascenso de la unión gastroesofágica y parte del fondo gástrico al tórax a través de una hernia hiatal por deslizamiento no visible en estudio previo. Se asocia a dilatación esofágica de hasta 37 mm de diámetro transverso con contenido líquido ya presente y sin cambios. No se observa lesiones óseas traumáticas ni destructivas en el esqueleto torácico. Espondilosis dorsal. Nódulo cutáneo anterior de 11 mm con densidad quística

IMPRESIÓN:
Examen sin evidencia de diseminación del primario conocido. Enfisema centroacinar leve sin cambios. Hernia hiatal por deslizamiento y dilatación esofágica. Ateromatosis aórtica.